Informe de TC de tórax
Hallazgos: Tráquea y bronquios permeables, de calibre normal. Parénquima pulmonar de estructura conservada, sin focos de condensación. Enfisema pulmonar en las regiones superiores. Grandes vasos de trayecto y calibre normal. Placa de ateroma calcificada en el cayado aórtico. Corazón de tamaño normal
Impresión: Enfisema pulmonar. Arterioesclerosis aórtica.